Hallazgos: Insuflación pulmonar adecuada. No se observa nódulos pulmonares. El árbol traqueobronquial principal se observa permeable. Las estructuras vasculares mediastínicas no presentan alteraciones. No se observan linfonodos mediastínicos aumentados de tamaño. Cámaras cardíacas de tamaño normal. Catéter de quimioterapia con su extremo distal en vena cava superior.
Impresión diagnóstica: Control de Ca gástrico. No se observa evidencias de extensión intratorácica.